TC de tórax
Hallazgos: Vía aérea central permeable. No se observa focos de condensación. Nódulo subpleural de 5 mm en el segmento anterior del lóbulo superior derecho (imagen 82). Trazas de enfisema centroacinar. No se observa derrame pleural ni pericárdico. Corazón de tamaño normal. Grandes vasos mediastínicos de trayecto calibre habituales. Adenopatía hiliar derecha de 11 mm. No se observa adenopatías mediastínicas ni axilares. Tiroides aumentada de tamaño con nódulo heterogéneo en el istmo que mide 31 x 16 mm. Escasa cantidad de tejido tímico en el mediastino anterior, posiblemente por hiperplasia. Pequeña hernia hiatal por deslizamiento. No se observa lesiones óseas traumáticas ni infiltrativas.
Impresión diagnóstica: Pequeña adenopatía hiliar derecha y pequeño nódulo subpleural del LSD, inespecíficos. Mínimo enfisema centroacinar. Nódulo tiroideo. Pequeña hernia hiatal.